INFORME DE TC DE TÓRAX

HALLAZGOS:
Árbol traqueo bronquial principal de calibre conservado y permeable. Dos nódulos pulmonares parcialmente calcificados en el segmento apical del lóbulo superior derecho de 12 y 7 mm respectivamente. No se identifican imágenes de condensación. Bandas atelectásicas planas bibasales. No se identifica neumotórax. derrame pleural laminar izquierdo. Se identifican defectos de llene a nivel de arteria pulmonar lobar inferior derecha y en arterias pulmonares segmentarias para los segmentos basales del lóbulo inferior izquierdo, compatibles con tromboembolismo pulmonar. El tronco de la arteria pulmonar se encuentra de calibre normal, llegando a medir hasta 24 mm en su diámetro máximo. La relación de diámetro ventrículo derecho - ventrículo izquierdo es menor a 1. Aorta torácica y troncos arteriales supraaórticos de calibre normales y permeables. Placas de ateromatosis cálcica a nivel de arco aórtico. Corazón de tamaño normal. No se identifica derrame pericárdico. No se observan linfonodos mediastínicos aumentados de tamaño.

IMPRESIÓN:
Tromboembolismo pulmonar agudo de rama lobar inferior derecha y para los segmentos basales del lóbulo inferior izquierdo, sin signos de sobrecarga del VD. Nódulos pulmonares apicales derechos calcificados de aspecto benigno. Bandas atelectásicas planas bibasales. Ateromatosis cálica de aorta torácica.